Informe de TC de tórax
Descripción de hallazgos: Vía aérea principal permeable, con secreciones en la tráquea y bronquios fuentes. Tubo traqueal a 33 mm de la carina. Extenso compromiso alveolar bilateral caracterizado por focos de relleno alveolar y vidrio esmerilado parcheados peribroncovasculares y periféricos, asociados a engrosamiento septal liso, constituyendo un patrón "en empedrado" en algunas zonas de los lóbulos superiores. Condensación y atelectasia de los lóbulos inferiores. Derrame pleural bilateral moderado, sin signos de organización. No se observa neumotórax. Grandes vasos mediastínicos de calibre conservado. Calcificaciones parietales aórticas. Corazón aumentado de tamaño. Calcificaciones en el anillo mitral, no se observa derrame pericárdico significativo. Linfonodos mediastínicos subaórticos y paratraqueales inferiores derechos de hasta 9 mm. Catéter central izquierdo con extremo distal en vena cava superior. Esqueleto torácico sin lesiones traumáticas o infiltrativas. Sobredistensión vesicular , con contenido hiperdenso y cálculo calcificado en el cuello vesicular. Leve cantidad de líquido libre peritoneal perihepático. Hiperdensidad en ambas pelvis renales.
Impresión diagnóstica: Hallazgos compatibles con neumonía multifocal. Moderado derrame pleural bilateral. Ateromatosis aórtica. Cardiomegalia. Colelitiasis. Ascitis leve.